Informe de TC de tórax

Hallazgos:
Adecuado contraste de la arteria pulmonar y sus ramas. No se observa defectos de llenado sugerentes de trombos. Tronco de la arteria pulmonar de calibre normal. Aorta torácica permeable, con calcificaciones parietales. Corazón con dilatación de la aurícula izquierda. No se observa derrame pericárdico. Extensas calcificaciones coronarias y signos de revascularización miocárdica. Leve derrame pleural bilateral. No se observaron adenopatías. Pequeña hernia hiatal por deslizamiento. Vía aérea principal permeable. No se observa focos de condensación. Extenso engrosamiento septal liso bilateral y del intersticio axial, asociado a opacidades parcheadas en vidrio esmerilado. Sin lesiones óseas de carácter agresivo. Alambres de esternotomía continuos. Signos de daño hepático crónico asociado a esplenomegalia y leve a moderada ascitis.

Impresión:
Sin evidencia tromboembolismo pulmonar. Signos de edema pulmonar. Leve derrame pleural bilateral. Dilatación de aurícula izquierda. Ateromatosis aortocoronaria.